TC DE TÓRAX
DESCRIPCIÓN DE HALLAZGOS: Árbol traqueobronquial principal permeable. No se observa focos de condensación ni nódulos de carácter sospechoso. Atelectasias lineales en segmento basal posterior derecho No se observa derrame pleural ni pericárdico. Corazón de tamaño normal. Grandes vasos mediastínicos de calibre y trayecto normales. Placas de ateroma calcificadas en arco aórtico. No se observa linfonodos mediastínicos de tamaño aumentado. Esqueleto óseo sin lesiones destructivas evidentes. Nódulo subcutáneo redondeado de 9mm en cuadrante inferoexterno de mama izquierda. Reservorio quimioterapia en región pectoral derecha, con extremo distal de catéter en vena braquiocefálica derecha.
IMPRESIÓN: Examen sin evidencias de diseminación en el tórax de primario conocido. Ateromatosis aórtica.